INFORME DE TC DE TÓRAX
HALLAZGOS: Árbol traqueo-bronquial principal permeable. No se observan imágenes de condensación ni nódulos sospechosos mayores de 5 mm. Engrosamiento pleural apical bilateral sin cambios. No se observa derrame pleural. Pericardio sin alteraciones. Corazón de tamaño normal. Grandes vasos mediastínicos de calibre y trayecto conservados. No se identifican linfonodos mediastínicos ni axilares aumentados de tamaño. Alteración difusa de la densidad ósea, con áreas líticas y otras osteoblásticas, sin cambios. Algunas secuelas de fracturas costales derechas. Reservorio de quimioterapia en región pectoral izquierda con catéter con extremo distal en vena cava superior. Prótesis mamarias bilaterales.
IMPRESIÓN: Estudio de seguimiento con lesiones óseas de aspecto secundario, sin cambios significativos.